Hallazgos: Grandes vasos mediastínicos de trayecto y calibre normal. Ateromatosis cálcica aórtica. Pulmones bien insuflados, sin imágenes de condensación. Numerosos nódulos bilaterales distribuidos difusamente con signos de progresión de la enfermedad de base. El nódulo del segmento posterior del lóbulo superior derecho mide 13 mm (previamente 14 mm), e infiltra el bronquio segmentario adyacente. El nódulo del segmento anterior del lóbulo superior derecho, mide actualmente 16 mm (previamente 11 mm) y contacta ampliamente la VCS y la rama arterial adyacente. El nódulo del segmento basal posterior del lóbulo inferior izquierdo, mide actualmente 17 mm (previamente 14 mm). Han aparecido numerosos nódulos distribuidos difusamente (no presentes en examen previo). No se observan linfonodos mediastínicos aumentados de tamaño. No se observa derrame pleural ni neumotórax. Corazón de tamaño normal. No se observa derrame pericárdico. Espondilosis dorsal. No se identifican lesiones líticas evidentes.
Impresión: Control de enfermedad neoplásica con progresión de diseminación intratorácica (aumento del tamaño y del número de metástasis pulmonares).